HALLAZGOS:
Árbol tráqueo-bronquial principal permeable. Grandes vasos mediastínicos de trayecto y calibre normal. Raíz de la arteria pulmonar mide 2.7 cm. Pulmones bien insuflados, sin imágenes de condensación. Nódulo de 2 mm en el segmento basal anterior del LID sin cambios. Leve derrame pleural bilateral. No se observa linfonodos mediastínicos aumentados de tamaño. Corazón de tamaño normal. Nódulo tiroideo en el lóbulo izquierdo con diámetro máximo de 2.2 cm, sin cambios con respecto a examen previo.

IMPRESIÓN:
Nódulo tiroideo izquierdo, sin cambios con respecto a examen previo.